Informe de TC de tórax

Descripción de hallazgos:
Tráquea y bronquios fuentes de calibre conservado, permeables. No se observa linfonodos mediastinicos aumentados de tamaño. Aorta torácica elongada, tortuosa y ectásica. En su segmento ascendente alcanza 46 mm de diámetro y en la porción descendente 4,2 cm. Ateromatosis calcificada aorto-coronario. Volúmenes pulmonares conservados. Pequeño nódulo calcificado en el segmento basal medial del lóbulo inferior derecho, de 3 mm. Discretas áreas de reticulación en ambes bases pulmonares, de localización periférica, que no traducen significado patológico, siendo esperables para la edad del paciente. Resto del parénquima pulmonar no presenta otras alteraciones. No hay derrame pleural ni signos de neumotórax. Incidentalemnete en cortes tomográficos de abdomen superior se observa granuloma calcificado esplénico de 12 mm. Corazón levemente aumentado de tamaño asociado a leve derrame pericárdico. Nódulo hipodenso cortical exofítico en el riñón izquierdo, no caracterizable en este estudio no contrastado.

Impresión:
Leve cardiomegalia Leve derrame pericárdico.